Informe de TC de tórax
Hallazgos: Árbol tráqueo-bronquial principal permeable. Pulmones bien insuflados, sin imágenes de condensación. Pequeños nódulos menores a 4 mm en el lóbulo superior derecho (imagen 28 Y 62) , segmento medial del lóbulo medio (imagen 86), segmento lingular (imagen 76). Grandes vasos mediastínicos de trayecto y calibre normal. No se observa derrame pleural. No se observa linfonodos mediastínicos aumentados de tamaño. Corazón de tamaño normal. Esqueleto óseo sin evidencia de lesión destructiva ni infiltrativa. Masa de partes blandas de 32 mm en la región superior de la mama derecha, con una pequeña calcificación adyacente de 3 mm.
Impresión: Estudio de diseminación Cáncer de mama . Pequeños nodulos pulmonares de naturaleza indeterminada.